Hallazgos:
Árbol traqueobronquial principal permeable. Grandes vasos mediastínicos de calibre y trayecto conservado. Moderada cantidad de elementos de enfisema pulmonar bilateral de predominio en los lóbulos superiores, con distribución centrilobulillar confluente en algunas zonas, y paraseptal asociado a presencia de bulas, Leve disminución de volumen de ambos campos pulmonares, de predominio izquierdo Opacidades reticulares bilaterales, de predominio periférico con algunas áreas de respeto subpleural, que se distribuye principalmente hacia los lóbulos superiores y segmentos superiores de ambos lóbulos inferiores, mayor a derecha. Este patrón se asocia a retículo intralobulillar y bronquiolectasias por tracción. Tenues opacidades bilaterales en vidrio esmerilado con distribución en mosaico, de predominio en los lóbulos superiores. Nódulo pulmonar con base pleural, de 8 mm compatible con linfonodo. Adenopatías paratraqueales inferiores derechas, subaórticas y carinales, de hasta 11 mm No se observa derrame pleural ni pericárdico Corazón de tamaño normal Ateromatosis calcificada aórtica, de los troncos supraaórticos y arterias coronarias HALLAZGOS: Moderado enfisema pulmonar bilateral. Enfermedad pulmonar intersticial difusa, con elementos de fibrosis, con patrón indeterminado. Ateromatosis calcificada aórtica, de los troncos supraaórticos y arterias coronarias